Hallazgos:
Se obtiene contraste adecuado de la arteria pulmonar y sus ramas. Se observa algunos artefactos de movimiento en los lóbulos superiores e inferiores. El tronco de la arteria pulmonar se observa de calibre en el límite normal superior. No se observa defectos de llene sugerente de trombos hasta ramas segmentarias. No se identifica focos de condensación. En ambos pulmones se observa algunas áreas de atenuación en vidrio esmerilado posiblemente por hipoinsuflación. No se observa septos engrosados. Cámaras cardiacas aumentadas de tamaño en forma global. No observa derrame pleural. No se observa neumotórax.

Impresión:
Examen negativo para tromboembolismo pulmonar.